Informe de TC de tórax
Descripción de hallazgos: Adecuada opacificación del tronco de la arteria pulmonar y sus ramas, sin identificarse defectos de llenado compatibles con trombos. Tronco de la arteria pulmonar dilatado, mide 36 mm, sin cambios. Aorta con dilatación de su porción ascendente de hasta 48 mm, algo mayor y dilatación fusiforme abdominal suprarrenal de hasta 31 mm. Presenta un aneurisma sacular parcialmente trombosado en el aspecto lateral izquierdo del arco, de significativo mayor tamaño, mide 10,7 x 6,9 cm (antes 5.4 cm), con desplazamiento hacia el lumen de las calcificaciones intimales, determina desplazamiento y compresión de las estructuras del mediastino adyacentes. No se observa extravasación del medio de contraste. Ateromatosis aórtica y de vasos supraaórticos. Corazón aumentado de tamaño, por dilatación de las aurículas, con relación VD/VI menor a 1. Ateromatosis coronaria. Calcificación valvular aórtica. Leve derrame pericárdico, con densidad algo mayor que el agua. No se observa derrame pleural. Linfonodos mediastínicos e hiliares bilaterales de hasta 16 mm, con calcificaciones, sin cambios. Ascenso de la cúpula frénica derecha. Vía aérea principal permeable. Leve enfisema paraseptal y trazas de enfisema centroacinar. Atelectasia parcial del lóbulo inferior derecho, de menor magnitud y bandas atelectásicas basales bilaterales. No se observan focos de condensación ni nódulos sospechosos. No se observan lesiones óseas de aspecto agresivo. Foco esclerótico de 5 mm en la octava costilla izquierda, no agresivo. Cambios degenerativos de columna cérvico-dosal. Ascenso de la cúpula frénica derecha, sin cambios. Tiroides levemente aumentada de tamaño. Quistes simples renales bilaterales de hasta 46 mm, sin cambios. Divertículos colónicos no complicados.
Impresión: Examen sin evidencia de tromboembolismo pulmonar. Aneurisma sacular parcialmente trombosado del arco aórtico, de significativo mayor tamaño, por sus características con un elevado riesgo de rotura. Leve derrame pericárdico. Dilatación de la aorta ascendente y descendente abdominal. Resto del estudio sin cambios.